Informe de TC de tórax
Hallazgos: Examen técnicamente artefactuado por movimientos respiratorios. Arbol traqueo-bronquial principal permeable. Pulmones hipoinsuflados. Atelectasia de lóbulo inferior derecho y de segmento posterior de lóbulo superior ipsilateral. Banda atelectásica subsegmentaria basal izquierda y de lóbulo superior. Derrame pleural moderado - severo de aspecto organizado. Corazón de tamaño normal. Configuración normal de grandes vasos mediastínicos. Ateromatosis aórtica y en arteria descendente anterior. No se observan linfonodos mediastínicos aumentados de tamaño. Esqueleto torácico sin lesiones óseas traumáticas ni destructivas. Riñón izquierdo con cambios postquirurgicos. Riñón derecho atrófico. Imagen hidroaérea de 56 x 16 mm en eje anteroposterior y en eje transverso, Tubo de drenaje con extremo distal en aspecto posterior de fosa renal izquierda. Retroneumoperitoneo en aspecto más anterior de fosa renal izquierda asociada a cambios inflamatorios de grasa perirrenal adyacente. Imagen litiásica en vesícula biliar. Tubo de drenaje en aspecto posterior de fosa renal izquierda.
Impresión: Severo derrame pleural derecho con signos de organización. Atelectasia de lóbulo inferior derecho y parcial de lóbulo superior asociado al derrame. Ateromatosis aorto-coronaria. Riñón izquierdo con cambios postquirúrgicos. Líquido y gas en la región perirrenal izquierda y escaso retroneumoperitoneo. Colelitiasis.